Hallazgos: Árbol tráqueo-bronquial principal permeable, tubo endotraqueal bien posicionado. Grandes vasos mediastínicos de trayecto y calibre normal. Pulmones bien insuflados, extensa condensación del lóbulo inferior izquierdo y de menor cuantía en el lóbulo inferior derecho. Opacidades en árbol en brote en segmentos posteriores y algunas áreas en vidrio esmerilado de lóbulos superiores. Derrame pleural bilateral leve, no hiperdenso. No se observa linfonodos mediastínicos aumentados de tamaño. Corazón de tamaño normal. Calcificaciones de la aorta.
Impresión diagnóstica: Focos de condensación y areas de bronquiolitis bilaterales asociados a derrame pleural. Ateromatosis aortica.